Tomografía computada de tórax
Hallazgos: Tráquea y bronquios permeables, de calibre normal. Enfisema pulmonar sin cambios al comparar con estudio anterior. No han aparecido nódulos pulmonares ni focos de condensación. Pequeño granuloma calcificado en el pulmón derecho. No se observa derrame pleural. Grandes vasos de trayecto y calibre conservado. Placa de ateroma calcificada en la pared aórtica y en arterias coronarias. Corazón de tamaño normal. Pericardio sin alteraciones. Linfonodos hiliares y mediastínicos normales. Vía venosa con extremo en vena cava superior.
Impresión: Examen sin hallazgos sugerentes de diseminación secundaria intratorácica. Enfisema pulmonar.